INFORME DE TC DE TÓRAX

HALLAZGOS:
Árbol traqueo-bronquial principal permeable, con algunas secreciones traqueales y tubo traqueal situado a 40 mm de la carina. Imágenes de condensación - atelectasia en ambos lóbulos inferiores. Pequeño nódulo pulmonar de 4 mm en segmento lateral del lóbulo medio (imagen 142) No se observa derrame pleural ni pericárdico. Corazón de tamaño normal. Ateromatosis coronaria. Grandes vasos mediastínicos de trayecto y calibre normales. No se observan linfonodos mediastínicos aumentados de tamaño. Esqueleto torácico sin lesiones traumáticas ni infiltrativas.

IMPRESIÓN:
Imágenes de condensación - Atelectasia de ambos lóbulos inferiores. Nódulo pulmonar derecho, inespecífico.